Tomografía computada de tórax
Hallazgos: Cambios postquirúrgicos de neumonectomía y toracoplastia a izquierda. Árbol traqueo-bronquial derecho principal permeable con engrosamiento de las paredes bronquiales en el lóbulo inferior. Patrón de atenuación en mosaico en el pulmón derecho, especialmente en el lóbulo inferior, con signos de atrapamiento aéreo en las fases de espirativas. Pequeño nódulo completamente calcificado en el segmento anterior del lóbulo superior derecho, benigno. No se observa nódulos sospechosos. No se observa derrame pleural ni pericárdico. Corazón aumentado de tamaño a expensas de las cámaras cardíacas derechas. Tronco de arteria pulmonar miden 38 mm de diámetro transverso, la aorta ascendente mide 38 mm a este mismo nivel. Ateromatosis calcificada aorto-coronaria y de menor cuantía en el origen de los vasos supraaórticos. No se observa linfonodos mediastínicos aumentados de tamaño. No se identifican lesiones óseas infiltrativas.
Impresión diagnóstica: Signos de bronquiolitis constrictiva derecha. Algunos signos de hipertensión pulmonar. Ateromatosis aorto-coronaria.